Informe de TC de tórax

Descripción de hallazgos:
Tráquea y bronquios principales de calibre conservado. Grandes vasos de trayecto y calibre conservado. Catéter de quimioterapia izquierda con extremo distal en vena cava superior. Pulmones adecuadamente insuflados. Opacidades de ditribucion peribroncovascular en el segmento basal anterior y lateral del lóbulo inferior derecho, compatiibles con un foco neumonico, No se observa derrame pleural ni neumotórax. Corazón de tamaño normal. No se observa derrame pericárdico. Adenopatía paratraqueal derecha e hiliar derecha de hasta 15 mm.

Impresión:
Imagen compatible con foco neumonico del lóbulo inferior derecho. Adenopatías paratraqueal e hiliar derecha de aspecto inespecífico.